Informe de TC de tórax
Descripción de hallazgos: Vía aérea principal permeable. Marcado ascenso del hemidiafragma izquierdo. Foco de condensación y atelectasia del lóbulo inferior izquierdo. Foco de condensación parcial del lóbulo inferior derecho. Enfisema paraseptal bilateral de predominio en lóbulos superiores. No se observa derrame pleural. Grandes vasos mediastínicos de calibre y trayecto conservado. Catéter subclavio derecho con extremo insinuado en aurícula derecha . Corazón de tamaño normal. Linfonodos mediastínicos de tamaño conservado.
Impresión diagnóstica: Condensación y atelectasia de los lóbulos inferiores, mayor a izquierda. Enfisema pulmonar.